Informe de TC de tórax

Descripción de hallazgos:
Traquea y bronquios principales permeables. Campos pulmonares bien expandidos . No hay condensaciones. No hay signos de enfermedad de vía aérea pequeña. No se observa derrame pleural. Corazón de tamaño normal. No hay derrame pericardio . Arterias pulmonares sin defectos de llenamiento.

Impresión diagnóstica:
Examen sin alteraciones evidentes.